Tomografía computada de tórax

Descripción de hallazgos:
Tráquea y bronquios principales permeables. En ambos lóbulos inferiores hay opacidades lineales de aspecto atelectásico también presentes en el lóbulo medio. En el segmento basal posterior del lóbulo inferior izquierdo hay un nódulo subpleural de 7 mm. Pequeños nódulos agrupados centro anterior del lóbulo superior derecho probablemente focos de bronquiolitis. Moderado enfisema pulmonar derecho de distribución preferentemente centro lobulillar. Aorta en arteria pulmonar de calibre en límites normales. Leve dilatación de la aorta ascendente hasta 40 mm. Corazón de tamaño normal. No observo derrame pleural ni pericárdico. Adenopatía paracardíaca izquierda de 7 mm. de diámetro menor. Enfisema, pequeño foco de bronquiolitis lóbulo superior derecho.

Impresión:
Adenopatía paracardíaca izquierda. Pequeños nódulos pulmonares de aspecto indeterminado. Atelectasias basales. Ateromatosis aórtica, dilatación de la aorta ascendente.